Tomografía computada de tórax

Hallazgos:
Ascenso gástrico retroesternal. No se observa colecciones líquidas mediastínicas. Dehiscencia de la anastomosis proximal, con colección en el base del cuello y trayecto fistuloso exteriorizado a piel. Derrame pleural encapsulado en el vértice del hemitórax derecho. Derrame pleural izquierdo de moderada cuantía, también con una distribución sugerente de loculación. No se observa foco de condensación. Cámaras cardiacas de tamaño normal. No se observa foco de condensación. Enfisema pulmonar. Arbol traqueo bronquial principal permeable. Trombosis de vena yugular derecha.